Tomografía computada de tórax
Hallazgos: Árbol traqueo-bronquial principal permeable. No se observa focos de condensación. Opacidad en vidrio esmerilado en el lóbulo superior derecho, sin cambios respecto estudio previo. No se observan nódulos sospechosos. Atelectasias basales derechas. No se observa derrame pleural. No se observa derrame pericárdico. Corazón de tamaño normal. Ateromatosis cálcica de arterias coronarias. Grandes vasos mediastínicos de trayecto y calibre normales. Ateromatosis cálcica aórtica y troncos supraaórticos. Catéter venoso subclavio izquierdo con extremo distal en vena cava superior. No se observa adenopatías mediastínicas. Esqueleto torácico sin lesiones traumáticas ni destructivas.
Impresión: Opacidad en vidrio esmerilado en el lóbulo superior derecho, que puede ser de origen inflamatorio - Infeccioso. Ateromatosis cálcica aortocoronaria y de troncos supraaórticos.